Informe de TC de tórax

Hallazgos:
Tráquea y bronquios fuentes permeables. Engrosamiento de las paredes bronquiales del pulmón derecho. Extensa masa pulmonar en el lóbulo superior izquierdo mal delimitada, que realza con el uso de medio de contraste, se extiende hasta el hilio ipsilateral e invade el mediastino anterior donde, contacta el pericardio, la pared lateral del arco - segmento proximal de la aorta descendente y la arteria pulmonar izquierda, amputa arteria, vena y bronquio para LSI e infiltra la pared del bronquio para el LII y bronquio fuente izquierdo hasta el nivel de la carina. Persiste el severo derrame pleural izquierdo, con discreta mayor atelectasia del pulmón ipsilateral. Engrosamiento y realce de la pleura parietal. Las múltiples adenopatías cervicales inferiores, prevasculares, paratraqueales superiores e inferiores derechas e izquierdas, hiliares, paracardiacas y mamaria interna izquierdas muestran similar realce que la masa tras el uso de contraste. El resto del examen no muestra cambios significativos.

Impresión:
Masa de aspecto neoplásico en lóbulo superior izquierdo con invasión mediastínica y múltiples adenopatías hiliares y mediastínicas bilaterales y extratorácias izquierdas. Severo derrame pleural izquierdo con atelectasia casi total del pulmón izquierdo.